Hallazgos: Árbol tráqueo-bronquial principal permeable. Grandes vasos mediastínicos de trayecto y calibre normal. Numerosas adenopatías mediastinicas e hiliares bilaterales parcialmente confluentes. En mediastino se observa compromiso de los grupos paratraqueales, compartimiento prevascular, subcarinal, paraaórticos, paraesofágicos, retrocrurales y paracardíacos. También se observa adenopátias axilares y supraclaviculares. Numerosos nódulos pulmonares solidos, el mayor de 16 mm en relacion a la cisura mayor izquierda, posiblemente linfonodo intrapulmones. No se observa derrame pleural. Corazón de tamaño normal.
Impresión: Hallazgos compatibles con desorden linfoproliferativo.